Hallazgos: Arbol tráqueobronquial permeable. No se observa imagen de condensación. Opacidad reticular lineal subpleural en el aspecto posterior del lóbulo inferior derecho, que posiblemente se debe al decúbito dorsal. No se observa derrame pleural. Grandes vasos mediastínicos de calibre y trayecto normales. Corazón de tamaño normal. Pericardio sin alteraciones. Linfonodos hiliares y mediastínicos de tamaño normal.
Impresión diagnóstica: Sin hallazgos sugerentes de diseminación secundaria intratorácica.